Tomografía computada de tórax

Antecedentes clínicos:
Sarcoma de partes blandas en cadera derecha. CA de próstata tratado el año 2010. Lesión ósea en noveno arco costal izquierdo en cintigrama.

Descripción de hallazgos:
Tráquea y bronquios principales permeables. Estructuras vasculares mediastínicas de trayecto y calibre normales. Pequeña placa calcificada en el arco aórtico. No se observan adenopatías mediastínicas. Adenopatías hiliares bilaterales de aproximadamente 10 mm de diámetro. Cámaras cardíacas de tamaño normal. Pericardio fino. No se observan nódulos pulmonares. Bocio multinodular. En el arco posterolateral de la novena costilla izquierda se observa fractura consolidada, sin evidencia de lesión lítica.

Impresión:
Fractura consolidada del arco posterolateral de la novena costilla izquierda. Adenopatías hiliares inespecificas. Bocio multinodular.